TC DE TÓRAX
DESCRIPCIÓN DE HALLAZGOS: Árbol traqueo-bronquial principal permeable. Enfisema centrolobulillar y paraseptal, de predominio en lóbulos superiores. Tres pequeños nódulos pulmonares calcificados de hasta 5 mm en el segmento apicoposterior del LSI. Superficies pleurales sin alteraciones. Corazón de tamaño normal. Pericardio sin alteraciones. Calcificaciones parietales aorticas, en arteria subclavia izquierda, tronco arterial braquiocefálico y de la válvula aortica. Grandes vasos mediastínicos de trayecto y calibre normales. No se observan linfonodos mediastínicos aumentados de tamaño. Esqueleto torácico sin lesiones.
IMPRESIÓN DIAGNÓSTICA: Enfisema centrolobulillar y paraseptal. Nódulos pulmonares calcificados de aspecto benigno. Ateromatosis cálcica aórtica y de troncos supraaorticos.